Tomografía computada de tórax
Descripción de hallazgos: Árbol traqueo-bronquial principal permeable, leve engrosamiento difuso de las paredes bronquiales. En el aspecto póstero-lateral derecho de la traquea se aprecia divertículo traqueal de 10 mm de diámetro mayor, con contenido aéreo. Pulmones adecuadamente insuflados, sin imágenes de condensación. No se aprecian nódulos sólidos, mayores a 3 mm. Pequeñas bandas atelectásicas basales izquierdas. Superficie pleural y pericardio sin alteraciones. Corazón de tamaño normal. Grandes vasos mediastínicos de trayecto y calibre normales. Ateromatosis parietal cálcica de la aorta. No se observan linfonodos mediastínicos aumentados de tamaño. Esqueleto torácico sin lesiones.
Impresión: Control de Ca. renal, sin evidencia macroscópica de diseminación intratorácica. Divertículo traqueal sin complicaciones.